Informe de TC de tórax
Hallazgos: Árbol traqueo-bronquial principal permeable. Engrosamiento pleural izquierdo difuso, concéntrico , nodular, con compromiso de la pleura mediastínica y cisura mayor, con calcificaciones irregulares en su espesor, lo que determina disminución importante del volumen pulmonar ipsilateral. La lesión pleural presenta estrecha relación con la aorta descendente y el ventrículo izquierdo, no identificándose un plano de clivaje claro con estas estructuras. El engrosamiento pleural descrito rodea estructuras como la arteria pulmonar izquierda y sus ramas para el lóbulo superior e inferior, así como también ambas venas pulmonares izquierdas. Signos de invasión de la vena pulmonar superior izquierda. No se observan signos de invasión de pared torácica. Al comparar con estudio previo no se observan cambios de significativos del engrosamiento descrito. No se evidencian focos de condensación ni imágenes nodulares mayores de 4 mm. En mediastino anterior se observa una imagen hipodensa, ovalada, que mide 20 x 15 mm, que corresponde a una adenopatía, y que aumento de tamaño respecto a examen previo. Superficie pleural derecha sin alteraciones, sin signos de derrame. Corazón de tamaño normal. Grandes vasos mediastínicos de trayecto y calibre normales. No se observa compromiso categórico de los arcos costales. Esqueleto torácico sin lesiones traumáticas ni infiltrativas evidentes.
Impresión: Engrosamiento pleural con las características descritas, de aspecto neoplásico, similar al estudio anterior. Adenopatía mediastínica anterior de mayor tamaño que en el estudio previo.